TC de tórax

Hallazgos:
Árbol tráqueo-bronquial principal permeable. No se observan imágenes de condensación. Pequeños nódulos calcificados de 2 mm de aspecto benigno en los lóbulos inferiores sin cambios Superficies pleural y pericárdica sin alteraciones Grandes vasos mediastínicos de trayecto y calibre normales, con algunas placas de ateromatosas Corazón de tamaño normal. No se observa linfonodos mediastínicos aumentados de tamaño. Tiroides de tamaño normal Esqueleto torácico sin lesiones traumáticas ni infiltrativas evidentes. Cálculos renales bilaterales

Impresión:
Examen sin evidencia diseminación intratorácica. Sin cambios respecto examen previo Ateromatosis aórtica.